Informe de TC de tórax

Hallazgos:
Árbol traqueo bronquial principal permeable. Leve engrosamiento de las paredes bronquiales. No se observa focos de condensación. Nódulos pulmonares bilaterales de mayor tamaño que en estudio previo, a modo de ejemplo el de mayor tamaño ubicado en el segmento posterior del LSD mide actualmente 17 mm (previo 10 mm) (imagen 118). No se observa derrame pleural ni neumotórax. Finas bandas atelectásicas derechas basales. Corazón de tamaño normal. Mínima cantidad de líquido pericárdico. Grandes vasos mediastínicos de trayecto y calibre normal. Fina banda hipodensa en rama arterial subsegmentaria basal izquierda. No se observa linfonodos mediastínicos aumentados de tamaño. Lesión expansiva de matriz condroide, de aspecto agresivo, en el arco anterior de la 2° costilla izquierda con componente de partes blandas que invade pleura, pericardio y grasa del mediastino anterior de aproximadamente 64 x 50 mm. (medía 27 x 23 mm) Numerosos osteocondromas en escápula derecha y costales. Lesiones focales de predominio esclerótico en cuerpos vertebrales dorsales y esternón, compatibles con lesiones secundarias, que estaba presente previamente. Lesión focal esclerótica del esternón de mayor tamaño.

Impresión:
Masa de aspecto agresivo del 2°arco costal izquierdo que invade pleura, pericardio y grasa mediastínica anterior adyacente. Metástasis óseas.